Informe de TC de tórax
Descripción de hallazgos: Traquea y bronquios permeables y de calibre conservado. Adenopatías mediastínicas e hiliares bilaterales, simétricas. Múltiples pequeños nódulos pulmonares que varían entre 2 y 4 mm. y se distribuyen principalmente en los lóbulos superiores siguiendo las estructuras broncovasculares. También se observan algunos nódulos aislados en los lóbulos inferiores y en lóbulo medio, relacionados con la superficie pleural o algunas estructuras vasculares. Nódulo de 10 mm. en el segmento superior del lóbulo inferior derecho, lobulado, en relación a un área de enfisema. Enfisema pulmonar centro lobulillar y paraseptal con bula de hasta 3 cm. de diámetro. Superficies pleurales normales. Grandes vasos de configuración y calibre normal. La arteria pulmonar principal mide 23 mm. Corazón levemente aumentado de tamaño.
Impresión: La presencia de adenopatías mediastínicas y nódulos de distribución perilinfática son compatibles con sarcoidosis. No se posible definir si alguno de los nódulos visualizados corresponde a un implante secundario. El nódulo de 10 mm del segmento superior del LID impresiona corresponder a una lesión distinta y plantea el diagnóstico diferencial con un primario pulmonar Enfisema pulmonar.